Tomografía computada de tórax

Descripción de hallazgos:
Tráquea y bronquios principales permeables. En el parénquima pulmonar no se observan nódulos, focos de condensación ni signos de enfermedad intersticial. Superficies pleurales normales. Banda atelectásica basal bilateral. Grandes vasos de configuración y calibre conservado. Corazón de tamaño normal. No se observan linfonodos hiliares o mediastínicos aumentados de tamaño. Esófago con contenido líquido en su interior. Engrosamiento inespecífico en la región de la unión gastroesofágica asociado a una adenopatía en el ligamento gastrohepático. Neumoperitoneo.

Impresión:
Examen sin hallazgos sugerentes de diseminación secundaria intratorácica.